TC de tórax
Descripción de hallazgos: Árbol traqueo bronquial principal permeable. Persiste nódulo en el segmento anterior del lóbulo superior derecho de 4 mm. Opacidades subpleurales de aspecto hipoventilatorio en la porción dependiente de los lobulos inferiores. No se evidencian focos de condensación pulmonar. No hay signos de derrame pleural ni neumotórax. Grandes vasos mediastínicos de calibre y trayecto conservado. Cámaras cardíacas de adecuada amplitud. No se evidencian adenopatías mediastínicas ni hiliares. Se evidencia pequeña hernia hiatal, con fondo gástrico en su interior.
Impresión: Nódulo pulmonar de lóbulo superior derecho, de aspecto indeterminado, sin cambios. Pequeña hernia hiatal.